Tomografía computada de tórax
Descripción de hallazgos: Se obtuvo buena representación del tronco y las ramas de la arteria pulmonar. No se observan defectos de llenado sugerentes de trombos. Calibre del tronco de la arteria pulmonar alcanza 2,2 cm. La relación entre el diámetro del ventrículo derecho y el ventrículo izquierdo es menor a 1. No se observa derrame pericárdico ni derrame pleural. A nivel del parénquima pulmonar no observo focos de condensación. Moderado enfisema paraseptal y centrolobulillar de predominio lóbulos superiores La arteria bronquial derecha nace de la aorta descendente y se observa levemente dilatada.
Impresión diagnóstica: Examen negativo para TEP.